Tomografía computada de tórax

Hallazgos:
Vía aérea principal permeable. Extenso vidrio esmerilado y menor medida focos de condensación en todo los lóbulos pulmonares de predominio periférico y en lóbulos inferiores. Se asocia a engrosamiento inter e intralobulillar (patrón de empedrado) y dilatación bronquiolar. Enfisema paraseptal sustancial y centroacinar leve, con compromiso de todos los lóbulos pulmonares, con bulas de hasta 39 mm en lóbulo medio. Se aprecian algunos focos aislados de panalización en segmentos basal posterior derecho y escasas calcificaciones dendrítiformes a este nivel. No se identifica derrame pleural ni neumotórax. Corazón de tamaño normal. No se identifica derrame pericárdico significativo. Grandes vasos mediastínicos de trayecto y calibre normales. No se observan linfonodos mediastínicos aumentados de tamaño.

Impresión:
Signos de enfermedad pulmonar difusa con algunos elementos de fibrosis. No es posible descartar concomitancia con neumonía por COVID-19.